Tomografía computada de tórax
Descripción de hallazgos: Examen técnicamente adecuado, con buena opacificación de la arteria pulmonar y sus ramas. No se observan defectos de llene en el árbol arterial pulmonar compatibles con trombos. Tronco de la arteria pulmonar de 29 mm de diámetro. Cámaras cardiacas de tamaño conservado, con relación VD/VI < 1 y aparente hipertrofia de VI. Grandes vasos mediastínicos sin alteraciones, con algunas placas de ateroma en aorta. No se identifican linfonodos mediastínicos aumentados de tamaño. No se observa derrame pleural Árbol traqueo-bronquial principal permeable. Pulmones adecuadamente insuflados, sin imágenes de condensación ni nódulos. Atelectasias subsegmentarias en ambas bases Esqueleto torácico sin lesiones destructivas. Espondilosis dorsal. Hernia hiatal, con ascenso de la unión gastroesofágica y contenido adiposo al tórax.
Impresión diagnóstica: Examen sin evidencias de tromboembolismo pulmonar. Tenue ateromatosis aórtica. Atelectasias bibasales. Hernia hiatal sin signos de complicación actual.